Informe de TC de tórax

Hallazgos:
Árbol traqueo-bronquial principal permeable. Pulmones adecuadamente insuflados, sin imágenes de condensación. Pequeños nódulos pulmonares subpleurales calcificados apical derecho e izquierdo y basal derecho. No han aparecido otros nódulos pulmonares. Superficies pleurales y pericardio sin alteraciones. Corazón de tamaño normal. Grandes vasos mediastínicos de trayecto y calibre normales. Pequeñas adenopatías en situación paraaórtica derecha y retrocrurales de hasta 8 mm, sin cambios. Elementos de fijación en columna dorsal distal y lumbar. Múltiples lesiones osteolíticas en el esqueleto torácico conocidas, sin cambios significativos. Secuela de fractura en el 7mo arco costal posterior izquierdo. Reservorio de quimioterapia con extremo distal del catéter en la vena innominada derecha.

Impresión:
Pequeñas adenopatías mediastínicas, sin cambios.